Tomografía computada de tórax

Hallazgos:
Vía aérea central principal permeable. No se identifican focos de condensación, opacidades en vidrio esmerilado ni nódulos pulmonares sospechosos. Grandes vasos mediastínicos de calibre y trayecto normal. Tronco de la arteria pulmonar de 27 mm. Corazón de tamaño normal. Superficies pleurales y pericardio sin alteraciones. Linfonodos mediastínicos menores de 10 mm. Esqueleto torácico sin lesiones agresivas. Foco de enostosis en un cuerpo vertebral dorsal bajo.

Impresión:
Estudio sin evidencia de neumonía multifocal.